INFORME DE TC DE TÓRAX

HALLAZGOS:
Árbol traqueobronquial principal permeable. Foco de condensación en el segmento basal posterior del lóbulo inferior derecho con rodeado de vidrio esmerilado. Mínimo derrame pleural derecho. Atelectasia basal izquierda y leve derrame pleural, mayor que en el lado derecho. Bandas atelectásicas subsegmentarias en ambas bases pulmonares. Cambios postquirúrgicos en el mediastino. No se observan colecciones ni gas. Corazón de tamaño normal. Válvula aórtica protésica in situ. Ateromatosis aórtica y coronaria. No se observan adenopatías hiliares o mediastínicas. Grandes vasos mediastínico de trayecto y calibres normales. El tronco de la arteria pulmonar mide 28 mm. Cambios degenerativos de columna dorsal. Dehiscencia de la esternotomía especialmente en la región del cuerpo esternal con separación de hasta 20 mm. y ocupación con líquido.

IMPRESIÓN DIAGNÓSTICA:
Foco de condensación basal derecho. Dehiscencia de la esternotomía. Atelectasias basales y leve derrame pleural bilateral. Cambios mediastinales postquirúrgicos. Válvula aórtica protésica in situ.